Informe de TC de tórax
Hallazgos: Árbol traqueo-bronquial principal permeable. Persisten opacidades lineales, con aspecto de atelectasia subsegmentarias en los segmentos anterior y posterior del LSD, lingular superior e inferior del LSI y basal posterior del LII, mínimo vidrio esmerilado en la periferia del lóbulo inferior derecho, inespecífico y sin cambios. No se han agregado focos de condensación. Pequeños nódulos calcificados menores a 4mm, de aspecto benigno. No se observan nódulos pulmonares de morfología sospechosa. Superficies pleurales y pericardio sin alteraciones. Corazón de tamaño normal. Ateromatosis calcificada coronaria, calcificaciones del plano valvular aórtico y mitral. Tronco de la arteria pulmonar mide 29 mm. Grandes vasos mediastínicos de trayecto y calibre normales. Ateromatosis calcificada del arco aórtico y aorta descendente. No se observan linfonodos mediastínicos aumentados de tamaño. Nódulo tiroideo izquierdo hipodenso de 8 mm. Esqueleto torácico sin lesiones de aspecto agresivo. Secuelas de fracturas en múltiples arcos costales derechos y en el cuerpo esternal. Marcados cambios degenerativos en columna dorsal, con acuñamiento anterior del cuerpo vertebral de T7.
Impresión diagnóstica: Examen sin evidencia de neumonía actual. Opacidades lineales, y mínima alteración intersticial inespecífica en lóbulos inferiores, sin cambios. Resto del examen sin cambios.